TC de tórax
Descripción de hallazgos: Traquea y bronquios principales permeables. Campos pulmonares bien expandidos . Areas de vidrio esmerilado en segmento basal posterior del lóbulo inferior derecho y en lóbulo medio. No hay signos de enfermedad de vía aérea pequeña. se observa derrame pleural derecho de leve cuantía . Corazón de tamaño normal. No hay derrame pericardio . Defectos de llene en ramas basales del lóbulo inferior derecho compatibles con tromboembolismo. Arteria pulmonar presenta un diámetro de 28 mm en su tronco.
Impresión: Trombo embolismo pulmonar de ramas basales del lóbulo inferior derecho. Derrame pleural derecho. Áreas de vidrio esmerilado en Pulmón derecho.